Descripción de hallazgos:
Artefacto de movimiento respiratorio. Árbol traqueo-bronquial principal permeable. Patrón micronodular y opacidades de relleno alveolar bilaterales, de predominio perihiliar y en lóbulos superiores, sin cambios significativos respecto a estudio previo. Se ha configurado un foco de condensación en el segmento lateral del lóbulo medio. Moderado derrame pleural bilateral, mayor que en estudio previo. Pericardio sin alteraciones. Corazón de tamaño normal. Tronco de la arteria pulmonar de 30 mm. Linfonodos mediastínicos sin cambios. Esqueleto torácico sin lesiones traumáticas ni infiltrativas evidentes. Catéter venoso central subclavio derecho con extremo distal en vena cava superior. Catéter multipropósito con extremo distal en porción posterior del hemitórax derecho, bien situado. Sonda enteral con extremo distal infradiafragmático. Ascitis.

Impresión:
Moderado derrame pleural bilateral, mayor que en estudio previo. Opacidades de relleno alveolar y patrón micronodular bilateral compatible con tuberculosis miliar, sin cambios significativos. Resto sin variaciones.